Informe de TC de tórax

Hallazgos:
Tráquea y bronquios principales permeables, de calibre normal. Múltiples focos en vidrio esmerilado panlobales y periféricas con áreas de relleno alveolar de predominio en ambos lóbulos inferiores. Atelectasias subsegmentarias en lóbulos inferiores. Sin derrame pleural ni neumotórax. Se observa linfonodos mediastínicos calcificados. Sin adenopatías. Corazón de tamaño normal. Sin derrame pericárdico. Grandes vasos mediastínicos de trayecto y calibre normal. Ateromatosis calcificada en aorta y vasos coronarios. Esqueleto torácico sin lesiones infiltrativas ni traumáticas evidentes. Cambios degenerativos en columna vertebral.

Impresión:
Hallazgos descritos son cosiderados típicos para neumopatía covid-19. Ateromatosis aortocoronaria.